HALLAZGOS:
Tráquea y bronquios principales permeables. Vasos mediastínicos de trayecto y calibre normal. Tronco de arteria pulmonar mide 26 mm. No se observa focos de condensación ni nódulos pulmonares de aspecto sospechoso. No se observa derrame pleural. No se observa linfonodos mediastínicos ni hiliares aumentados de tamaño. Corazón de tamaño normal. No se observa derrame pericárdico. Tiroides de tamaño conservado, con pequeño nódulo calcificado en el lóbulo derecho. Esqueleto torácico sin lesiones traumáticas ni destructivas.

IMPRESIÓN:
Examen sin imágenes sugerentes de compromiso metastásico. Pequeño nódulo tiroideo derecho.